Tomografía computada de tórax

Hallazgos:
Leve artefacto por movimiento respiratorio. Vía aérea principal permeable. No se observa focos de condensación ni nódulos pulmonares mayores de 4 mm. No se observa derrame pleural. Grandes vasos del mediastino permeables y de calibre conservado. Corazón normal. Calcificaciones del anillo mitral y de la pared de la aorta. No se observa derrame pericárdico. Linfonodos mediastínicos de tamaño normal. No se observa adenopatías hiliares ni axilares. Nódulo hipodenso tiroideo derecho de 8 mm. Esqueleto torácico sin lesiones destructivas.

Impresión:
Sin evidencias de diseminación secundaria. Ateromatosis aórtica. Pequeño nódulo tiroideo derecho.